TC de tórax

Descripción de hallazgos:
Árbol tráqueo-bronquial principal permeable. Grandes vasos mediastínicos de trayecto y calibre normal. Corazón de tamaño normal. Pulmones bien insuflados, sin imágenes de condensación. Se observa pequeño nódulo calcificado de 3 mm en segmento ápico-posterior del pulmón izquierdo. No se observa derrame pleural. No se observa linfonodos mediastínicos aumentados de tamaño.

Impresión:
Examen sin hallazgos sugerentes de diseminación secundaria.